TC de tórax

Hallazgos:
Artefactos de movimiento que limitan técnicamente el examen, con adecuada opacificación de la arteria pulmonar y sus ramas principales y segmentarias. No se observan defectos de llene en el árbol arterial pulmonar evaluable compatibles con trombos. Tronco de la arteria pulmonar de 26 mm de diámetro. Cámaras cardiacas de tamaño conservado, con relación VD/VI < 1. Calcificaciones en vasos coronarios. Aorta de calibre normal, con múltiples placas ateromatosas calcificadas. Resto de grandes vasos mediastínicos sin alteraciones. No se observan linfonodos mediastínicos aumentados de tamaño. Superficies pleurales y pericardio sin alteraciones. Árbol traqueo-bronquial principal permeable. Moderado enfisema bilateral, mayor en los lóbulos superiores. Ocupación alveolar en la base pulmonar izquierda, de aspecto reticulado posiblemente por la superposición con el enfisema. No se observan nódulos sospechosos. Esqueleto torácico sin lesiones destructivas.

Impresión:
Examen técnicamente limitado, sin evidencias de tromboembolismo pulmonar. Moderado enfisema bilateral. Hallazgos compatibles con condensación basal izquierda.